Tomografía computada de tórax

Hallazgos:
Árbol traqueo-bronquial principal permeable. Pulmones adecuadamente insuflados, sin imágenes de condensación. Nódulo pulmonar de 4 mm en el segmento posterior del lóbulo superior derecho, sin cambios con respecto a estudio previo. Superficies pleurales y pericardio sin alteraciones. Corazón de tamaño normal. Ateromatosis cálcica leve del arco aórtico. Grandes vasos mediastínicos de trayecto y calibre normales. No se observan linfonodos mediastínicos aumentados de tamaño. Masa con densidad grasa, de contornos bien definidos, de similares dimensiones con respecto a examen previo, que compromete la región apical del hemitórax y mediastino superior derecho. Esqueleto torácico sin lesiones traumáticas ni infiltrativas evidentes.

Impresión diagnóstica:
Lesión de estirpe lipomatosa de hemitórax superior derecho, sin cambios significativos. Ateromatosis cálcica aórtica.